Tomografía computada de tórax

Descripción de hallazgos:
Árbol tráqueo-bronquial principal permeable. Grandes vasos mediastínicos de trayecto y calibre normal. Pulmones bien insuflados, sin imágenes de condensación. Nódulos calcificados subpleurales de 2 y 3 mm en segmentos basales del LII (img 311, 169). Nodulo no calcificado de 3 mm en segmento anterior del LSD (img 102). No se observa derrame pleural. No se observa linfonodos mediastínicos aumentados de tamaño. Corazón de tamaño normal. Calcificaciones coronarias. Fenómenos degenerativos de la columna dorsal.

Impresión diagnóstica:
Nódulo pulmonar de naturaleza indeterminada. Multiples granulomas calcificados pulmonares. Ateromatosis coronaria.